TC de tórax
Hallazgos: Dilatación severa del tronco y las ramas periféricas de la arteria pulmonar. Diámetro transverso del tronco de la arteria pulmonar alcanza 49 mm. Las ramas intrapulmonares se ven permeables, con falta de representación en fases precoces de la arteria para el lóbulo inferior izquierdo, lo que impresiona por flujo lento, puesto que en fases más tardías hay contraste en esta estructura. Tráquea y bronquios principales permeables. Abundantes bronquiectasias quísticas y en racimo, en ambos lóbulos superiores, el lóbulo inferior izquierdo se encuentra reemplazado por bronquiectasias y atelectasia cicatricial sin parénquima funcionante. El resto del parénquima pulmonar se observa con patrón de atenuación en mosaico. No observo focos de consolidación parenquimatosa. No observo derrame pleural ni pericárdico. Corazón aumentado de tamaño por crecimiento de cavidades derechas. Aorta torácica con calcificación parietal. No observo drenaje venoso anómalo.
Impresión diagnóstica: Hipertensión pulmonar severa. Examen negativo para tromboembolismo pulmonar actual. Sobrecarga de ventrículo derecho. Extensa y severa alteración difusa de la vía aérea, con bronquiectasias, atrapamiento aéreo, y atelectasia cicatricial del lóbulo inferior izquierdo.